TC de tórax

Descripción de hallazgos:
Los nódulos pulmonares no han variado de tamaño. El nódulo de mayor tamaño se observa en el segmento ápico posterior del lóbulo superior izquierdo, mide 6,5 mm Densidades perifericas de aspecto residual en el lóbulo superior derecho, sin cambios Broncocele calcificado en el lóbulo medio, sin cambios. Grandes vasos mediastinicos sin alteraciones, salvo algunas placas ateromatosas calcificadas en las paredes aorticas No se observan linfonodos hiliares o mediastínicos aumentados de tamaño.

Impresión diagnóstica:
Pequeños nódulos pulmonares sin cambios al comparar con estudio anterior.